TC DE TÓRAX
ANTECEDENTES CLÍNICOS: Control tumor retroperitoneal resecado el año 2012.
HALLAZGOS: Parénquima pulmonar sin focos de condensación o nódulos sospechosos. Banda parenquimatosa de aspecto residual en el lóbulo medio. Superficies pleurales normales. Corazón y grandes vasos normales. Linfonodos hiliares y mediastínicos sin alteraciones. Estructura ósea sin lesiones.
IMPRESIÓN: Examen sin hallazgos sugerentes de diseminación.